Informe de TC de tórax
Descripción de hallazgos: Artefacto de movimiento que limita parcialmente la evaluación. Tráquea y bronquios principales permeables. No se observan imágenes de condensación. Tenues opacidades reticulares en bases pulmonares, inespecíficas. Pequeños nódulos pulmonares bilaterales de hasta 4 mm, p.ej. los localizados en los segmentos anterior del lóbulo superior derecho (imagen 71), anterior del lóbulo superior izquierdo (imagen 72), superior del lóbulo inferior izquierdo (imagen 112) y basal lateral del lóbulo inferior izquierdo (imagen 200). Nódulo sólido de morfología triangular y adosado a la cisura en segmento posterior de lóbulo superior derecho de 4 mm, con aspecto de linfonodo intrapulmonar (imagen 83). Leve enfisema de predominio paraseptal en lóbulos superiores. Pericardio sin alteraciones. No se observa derrame pleural. Corazón de tamaño normal. Grandes vasos mediastínicos de calibre y tamaño conservados. Placas ateromatosas hipodensas parcialmente calcificadas en aorta y vasos supraaórticos. Adenopatía paratraqueal inferior izquierda de 13mm. Numerosas adenopatías axilares bilaterales, de predominio a derecha, la de mayor tamaño de hasta 22 mm a derecha en su eje axial menor. Algunas adenopatías cervicales inferiores y supraclavicular de hasta 10 mm. Esqueleto torácico sin lesiones infiltrativas evidentes. Imágenes sugerentes de secuelas de fracturas en de arcos costales anteriores del 5° al 7º izquierdos y del 2° al 5° derechos. Fractura con acuñamiento anterior del cuerpo vertebral de T12. Nódulo tiroideo derecho hipodenso de 10 mm. Nódulo suprarrenal izquierdo de 12 mm (densidad 42uh). Lesión hipodensa hepática de 14 mm, no caracterizable en este estudio. Pequeña hernia hiatal por deslizamiento.
Impresión diagnóstica: Nódulos pulmonares bilaterales de naturaleza indeterminada. Leve enfisema pulmonar. Numerosas adenopatías axilares bilaterales mayores a derecha y adenopatías cervicales inferiores. Adenopatía paratraqueal inferior izquierda. ¿síndrome linfoproliferativo?. Ateromatosis aórtica y de vasos supraaórticos. Hernia hiatal. Nódulo tiroideo derecho. Nódulo suprarrenal izquierdo de naturaleza indeterminada. Lesión hipodensa hepática, no caracterizable en este estudio.